Descripción de hallazgos:
Vía aérea principal permeable. No se observa condensaciones. Significativo aumento de tamaño de algunos de los nódulos descritos en examen previo, como ejemplo, el nódulo del segmento anterior del lóbulo superior izquierdo que medía 4 mm mide 12 mm (imagen 98), un nódulo asociado a vaso de 9 mm en la língula previamente medía 2 mm (imagen 157) y un nódulo paracisural derecho de 6 mm mide 10 mm (imagen 138). También han aparecido otros nódulos, p.ej. un nódulo del segmento basal anterior del lóbulo inferior derecho de 6 mm (imagen 204 y otra el segmento basal anteromedial del lóbulo inferior izquierdo de 9 mm (imagen 232). Están un nódulo del segmento apicoposterior de lóbulo superior izquierdo ha disminuido de 6 a 1 mm. No se observa derrame pleural ni pericárdico. Grandes vasos mediastínicos permeables y de calibre normal. Corazón de tamaño normal. No se observa adenopatías. Tejido tímico en mediastino anterior, posiblemente hiperplasia. Reservorio de quimioterapia subcutáneo pectoral derecho, con extremo de catéter en vena cava superior. Sin lesiones óseas de carácter agresivo.

Impresión diagnóstica:
Nódulos pulmonares bilaterales compatibles con implantes secundarios, varios de mayor tamaño que en estudio previo.